TC de tórax

Hallazgos:
Vía aérea central permeable. Engrosamiento septal liso difuso asociado a opacidades parcheadas en vidrio esmerilado de predominio peribroncovascular, que comprometen todos los lóbulos pulmonares. Nódulos centrolobulillares predominentemente subsólidos bilaterales, de predominio superior derecho. Nódulo sólido de 6 mm en segmento basal posterior del LII (imagen 275). Otro de 3 mm apical derecho (imagen 101), éste último sugerente de tapón mucoso. Bandas atelectásicas en ambos lóbulos inferiores, língula y LM. Superficies pleurales sin alteraciones. Cardiomegalia a expensad de dilatación auricular izquierda. Ateromatosis coronaria. Calcificaciones en planos valvulares aórtico, tricuspídeo y pulmonar. Pericardio fino. Marcado aumento de calibre de la arteria pulmonar y sus ramas, a nivel del tronco mide 43 mm. Calcificaciones excéntricas parietales en tronco de arteria pulmonar, arteria lobar e interlobar derechas y segmentarias lobares inferiores. Algunas arterias periféricas dilatadas y en morfología algo arrosariada. Ateromatosis aórtica. Adenopatía paratraqueal superior derecha de 10 mm, paratraqueales inferiores bilaterales de hasta 16 mm, hiliares bilaterales de hasta 12 mm, en cadena mamaria izquierda (2) y derecha (1) de hasta 5 mm y dos pequeñas epipericárdicos de hasta 6 mm. No se observa lesiones óseas de aspecto agresivo.

Impresión:
Signos pulmonares concordantes con infiltración leucémica asociados a adenopatías mediastínicas, hiliares y en cadenas mamarias internas en contexto de síndrome linfoproliferativo conocido. Signos de tromboembolismo pulmonar crónico con severa dilatación de la arteria pulmonar y nódulos centrolobulillares concordantes con hipertensión pulmonar secundaria. Dilatación auricular izquierda. Degeneración esclerótica valvular aórtica, tricuspídea y pulmonar. Ateromatosis aortocoronaria.